Informe de TC de tórax
Hallazgos: Tráquea y árbol bronquial principal permeables y de configuración normal. No se identifican imágenes de condensación ni masas pulmonares. En el segmento basal posterior y superior del lóbulo inferior izquierdo, existen dos nódulos calcificados de 2 mm. Enfisema paraseptal de predominio en ambos vértices pulmonares. No hay derrame pleural ni neumotórax. Aorta torácica, arteria pulmonar y troncos arteriales supraaórticos permeables y de calibres conservados. Corazón de tamaño normal. No hay signos de derrame pericárdico. No se identifican linfoadenopatías mediastínicas.
Impresión: Enfisema pulmonar.